TOMOGRAFÍA COMPUTADA DE TÓRAX

HALLAZGOS:
Vía aérea central permeable. Parénquima pulmonar de volumen y arquitectura normales, presentando atelectasia subsegmentarias del lóbulo medio y la língula. No observo derrame pleural ni neumotórax. No se demostró nódulos pulmonares sospechosos. Superficies pleurales, pericardio sin alteraciones. Corazón y vasos mediastino de calibre y trayecto normal, mediastino libres, sin adenopatías. No hay derrame pleural ni neumotórax.

IMPRESIÓN:
Sin evidencia de diseminación torácica.